INFORME DE TC DE TÓRAX

DESCRIPCIÓN DE HALLAZGOS:
Pulmones hipoinsuflados y con artefactos de movimiento que limitan la calidad del examen. Árbol traqueo-bronquial principal permeable. Bandas atelectásicas subsegmentarias de ambos lóbulos inferiores y lingular. Tenues opacidades en vidrio esmerilado parcheadas y difusas que pudiesen ser secundarias a fenómenos de hipoventilación. No se identifican imágenes de condensación ni nódulos sospechosos evidentes. Leve derrame pleural bilateral, mayor a izquierda. No se identifica neumotórax. Aumento del tamaño cardíaco global, sin derrame pericárdico. Prótesis valvular mitral, tricúspide y aórtica. Dilatación del tronco arteria pulmonar, mide 35 mm. Resto de los grandes vasos mediastínicos de calibre normal. Ateromatosis aórtica y de vasos supraaórticos. Marcapasos en región pectoral izquierda con extremo de electrodos en orejuela derecha y ventrículo derechos. No se observan linfonodos mediastínicos ni axilares aumentados de tamaño. Esqueleto torácico sin lesiones infiltrativas. Alambres de esternotomía alineados y continuos.

IMPRESIÓN:
Leve derrame pleural bilateral, mayor a izquierda. Cardiomegalia global. Ateromatosis aórtica y de vasos supraaórticos.